TOMOGRAFÍA COMPUTADA DE TÓRAX

DESCRIPCIÓN DE HALLAZGOS:
Árbol tráqueo-bronquial principal permeable. Pulmones sin focos de condensación. Pequeños nódulos pulmonares de 3 mm en el segmento lateral del lóbulo medio, basal anterior del lóbulo inferior derecho y basal posterior del lóbulo inferior izquierdo y de 2 mm en segmento basal lateral del lóbulo inferior izquierdo. No se observa derrame pleural. No se observa linfonodos mediastínicos aumentados de tamaño. Grandes vasos mediastínicos de trayecto y calibre normales. Placas de ateroma calcificadas en aorta y troncos supraaórticos. Corazón de tamaño normal. Placas de ateroma calcificadas en arterias coronarias. No se observa lesiones de aspecto agresivo en el esqueleto torácico. Imágenes nodulares en región mamaria derecha.

IMPRESIÓN:
Pequeños nódulos pulmonares bilaterales de naturaleza indeterminada. Ateromatosis cálcica aórtica, de troncos supraaórticos y arterias coronarias.